INFORME DE TC DE TÓRAX
DESCRIPCIÓN DE HALLAZGOS: Aorta torácica permeable y de calibre conservado, sin engrosamientos parietales, hematoma intramural ni flap de disección. Orígenes de los troncos supraaórticos, tronco celíaco, arteria mesentérica superior y arterias renales permeables y de calibre normal. Tronco de la arteria pulmonar de calibre normal. No se observa trombos en sus ramas principales. Árbol tráqueo bronquial principal permeable. No se observa focos de condensación. Bula apical derecha de 14 x 9 mm. Nódulo subpleural de 4 mm en el segmento basal lateral del lóbulo inferior izquierdo, inespecífico. No se identifica nódulos pulmonares sospechosos. No se observa derrame pleural. Corazón de tamaño normal. Pericardio sin alteraciones. No se observan linfonodos mediastínicos mayores a 10 mm. Esqueleto torácico sin lesiones traumáticas ni destructivas.
IMPRESIÓN: Bula apical derecha. Resto del examen sin hallazgos significativos.